Descripción de hallazgos: Traquea y bronquios principales permeables y de calibre conservado. Ambos pulmones se observan focos de relleno alveolar que comprometen el segmento posterior del lóbulo superior derecho, segmento medial del lóbulo medio y anterior del lóbulo inferior derecho, y a izquierda los segmentos basales del lóbulo inferior. Se asocian a nódulos centro lobulillares, algunos con morfología de árbol en brote que se distribuyen en estos mismos segmentos y también en otras zonas pulmonares. No se observa derrame pleural. Grandes vasos de configuración y calibre conservado. Ateromatosis aórtica. Corazón de tamaño normal. No se observa linfonodos hiliares o mediastínicos aumentados de tamaño. Glándulas supra renales normales.
Impresión: Las alteraciones observadas en el parénquima pulmonar son compatibles con una enfermedad infecciosa. Ateromatosis aórtica.